TC de tórax

Hallazgos:
Árbol traqueo-bronquial principal permeable. No se observa imágenes de condensación. Nódulo pulmonar sólido en el segmento apical del lóbulo superior derecho, mide 3 mm (imagen 48), sin cambios respecto a examen previo. No han aparecido nuevos nódulos pulmonares. Superficies pleurales y pericardio sin alteraciones. No se observa derrame pleural. Corazón de tamaño normal. Grandes vasos mediastínicos de trayecto y calibre normal. No se observa linfonodos mediastínicos aumentados de tamaño. Reservorio de quimioterapia en región pectoral izquierda, con extremo distal en vena cava superior. Esqueleto torácico sin evidencia de lesiones infiltrativas. Fracturas con signos de consolidación en evolución de arcos costales anteriores izquierdos.

Impresión:
Pequeño nódulo pulmonar derecho de naturaleza indeterminada, estable en tamaño.